Informe de TC de tórax
Hallazgos: Tráquea y bronquios principales permeables. Grandes vasos mediastínicos de calibre y trayecto conservados. Mínimas placas ateromatosas calcificadas en la aorta. Aumento del tamaño de la lesión cavitada del segmento posterior del lóbulo superior derecho, actualmente exhibe un nivel hidroaéreo y mide 43 x 36 mm en sus diámetros mayores es de pared delgada y determina leve retracción del parénquima adyacente. No se observa otros nódulos ni imágenes de condensación. Bandas atelectásicas lingulares. Leve enfisema paraseptal y centrolobilillar. Superficie pleural sin alteraciones, no hay derrame pleural. Corazón de tamaño normal. No se observa derrame pericárdico. Linfonodo paratraqueal inferior izquierdo de 11 mm. Secuelas de fracturas de arcos posteriores desde séptima a décima costillas izquierdas. No se observa lesiones infiltrativas. Espondilosis dorsal. Hernia hiatal por deslizamiento. Nódulo con densidad de tejido adiposo en el plano muscular de la pared torácica lateral derecha, posiblemente lipoma, mide 33 mm.
Impresión: Masa cavitada del LSD, de mayor tamaño que en examen previo, posiblemente sea de origen neoplásico. Pequeña adenopatía paratraqueal inferior izquierda. Ateromatosis aórtica. Hernia hiatal. Leve enfisema pulmonar.